TOMOGRAFÍA COMPUTADA DE TÓRAX

DESCRIPCIÓN DE HALLAZGOS:
Árbol traqueo bronquial principal permeable. Nódulo sólido de 5 mm de diámetro en el segmento basal lateral del lóbulo inferior derecho, sin cambios. Nódulos pulmonares calcificados sin cambios. Grandes vasos mediastínicos de calibre y trayecto normal. No se observan linfonodos aumentados de tamaño. No se observa derrame pleural. Lesión hipodensa hepática sin cambios respecto a exámenes previos.

IMPRESIÓN DIAGNÓSTICA:
Nódulo pulmonar sólido de 5 mm de diámetro de naturaleza indeterminada, sin cambios respecto a exámenes previos. Nódulos pulmonares calcificados de aspecto benigno. Lesión hipodensa hepatica sin cambios respecto a exámenes previos.